Tomografía computada de tórax

Descripción de hallazgos:
Artefacto movimiento respiratorio e hipoinsuflación, que limita parcialmente el examen. En este contexto se logra buena opacificación de la arteria pulmonar y sus ramas, no identificando defectos de llene en el árbol arterial pulmonar compatibles con trombos. Tronco de la arteria pulmonar de 28 mm de diámetro. Cámaras cardiacas de tamaño conservado, con relación VD/VI < 1. Calcificaciones en vasos coronarios. Grandes vasos mediastínicos de calibre y trayecto normales. Placas ateromatosas calcificadas en aorta y troncos vasculares supraaórticos. No se observan linfonodos mediastínicos aumentados de tamaño. Pericardio sin alteraciones. Se ha agregado derrame pleural bilateral laminar y bandas atelectásicas subsegmentarias bibasales. Engrosamiento pleural en el aspecto basal posterior izquierdo inespecífico, sin cambios Árbol traqueo-bronquial principal permeable. Engrosamiento bronquial difuso bilateral. Pulmones sin focos de condensación ni nódulos sospechosos. Persisten las tenue densidades centrolobulillares en ambos lóbulos superiores. Escaso enfisema centrolobulillar y paraseptal. Esqueleto torácico sin lesiones agresivas

Impresión diagnóstica:
Examen sin evidencias de tromboembolismo pulmonar. Se ha agregado mínimo derrame pleural bilateral. Trazas de enfisema pulmonar y tenues densidades centrolobulillares en relación a bronquiolitis respiratoria asociada al hábito tabáquico. Ateromatosis aortocoronaria y de vasos supraaórticos.